Antecedentes: Neoplasia sigmoidea. Nódulo pulmonar derecho. Control.
Hallazgos: Tráquea y bronquios permeables. El nódulo pulmonar derecho aumentado de tamaño, mide 19 mm en este control. No se observan otros nódulos. No se observan focos de condensación. Superficies pleurales normales, sin derrame. Corazón y grandes vasos sin cambios. No se observan adenopatías hiliares o mediastínicas. Hernia hiatal por deslizamiento. Cambios degenerativos de columna.
Impresión: Aumento de tamaño del nódulo pulmonar derecho, compatible con metástasis.